Informe de TC de tórax

Hallazgos:
Examen técnicamente adecuado, con buena opacificación de la arteria pulmonar y sus ramas. No se observan defectos de llene en el árbol arterial pulmonar compatibles con trombos. Tronco de la arteria pulmonar de 19 mm de diámetro. Cámaras cardiacas de tamaño conservado, con relación VD/VI < 1. No se observan trombos intracavitarios. Grandes vasos mediastínicos sin alteraciones. No se observan linfonodos mediastínicos aumentados de tamaño. Superficies pleurales y pericardio sin alteraciones. Árbol traqueo-bronquial principal permeable. Pulmones sin imágenes de condensación ni nódulos sospechosos mayores 5 mm. Opacidades en el aspecto posterior de ambos campos pulmonares, posiblemente por hipoinsuflación. Esqueleto torácico sin lesiones agresivas evidentes.

Impresión diagnóstica:
Examen sin evidencias de tromboembolismo pulmonar.